TOMOGRAFÍA COMPUTADA DE TÓRAX
HALLAZGOS: Nódulos tiroideos bilaterales, sin cambios, Árbol tráqueo-bronquial principal permeable. Grandes vasos mediastínicos de trayecto y calibre normal, con una placa calcificada en arco aórtico. Pulmones bien insuflados, sin imágenes de condensación. Nódulos calcificados apicales y basal derecho, de aspecto benigno. Bandas atelectásicas bibasales. No se observa derrame pleural. No se observa linfonodos mediastínicos aumentados de tamaño. Corazón de tamaño normal.
IMPRESIÓN: Nódulos pulmonares calcificados, sin variación en comparación a examen previo.